TC de tórax
Hallazgos: En el territorio vascular pulmonar no se observan defectos de llene. El tronco de la arteria pulmonar principal, mide 24 mm. Corazón de tamaño normal. La relación VD - VI es menor de 1. La aorta ascendente mide 33 mm y la aorta descendente 26 mm. Placas calcificadas en la pared aórtica y las arterias coronarias. Linfonodos mediastínicos de tamaño normal. Tráquea y bronquios permeables y de calibre conservado. Engrosamiento bronquial difuso. Opacidades de aspecto atelectásico basal bilateral. Superficies pleurales normales. Tubo de traqueostomía bien posicionado.
Impresión: Sin evidencias de tromboembolismo pulmonar. Ateromatosis aórticas y de arterias coronarias. Engrosamiento bronquial bilateral.